Tomografía computada de tórax
Descripción de hallazgos: Examen técnicamente adecuado, con buena opacificación de la arteria pulmonar y sus ramas. No se observan defectos de llene en el árbol arterial pulmonar compatibles con trombos. Tronco de la arteria pulmonar de 23 mm de diámetro. Cámaras cardiacas de tamaño conservado, con relación VD/VI < 1. Dilatación de arterias bronquiales a derecha, mide 3 mm. Grandes vasos mediastínicos sin alteraciones. No se observan linfonodos mediastínicos aumentados de tamaño. Superficies pleurales y pericardio sin alteraciones. Árbol traqueo-bronquial principal permeable. Pulmones adecuadamente insuflados, sin imágenes de condensación ni nódulos. Bronquiectasias y bandas atelectásicas en el segmento posterior del lóbulo superior derecho. Algunas imágenes de árbol en brote y nódulos centrlobulillares en LSD. Esqueleto torácico sin lesiones. Incurvación escoliótica de convexidad derecha y espondilosis dorsal. Nódulo tiroideo derecho que mide hasta 8 mm.
Impresión: Examen sin evidencias de tromboembolismo pulmonar. Bronquiectasias y bandas atelectásicas del lóbulo superior derecho de posible origen cicatricial. Dilatación de arteria bronquial derecha. Signos de bronquiolitis infecciosa en lóbulo superior derecho. Nódulo tiroideo derecho.